Tomografía computada de tórax
Antecedentes: Shock distributivo.
Hallazgos: Tubo traqueal bien situado. No se observan focos de condensación. Opacidades en vidrio esmerilado en la regiones superiores, más evidente a derecha, inespecíficas. Leve atelectasia basal posterior asociada a derrame pleural marginal bilateral. Aorta torácica de trayecto y calibre conservado. Placas de ateroma en la pared aórtica. Aumento de calibre del tronco de arteria pulmonar, mide 33 mm. Las cavidades cariacas derechas son prominentes, particularmente la aurícula. No se observan adenopatías hiliares o mediastínicas. Linfonodos cervicales inferiores axilares normales. Estructura ósea sin lesiones destructivas o infiltrativas.
Impresión diagnóstica: Opacidades en vidrio esmerilado superiores inespecíficas. Derrame pleural marginal bilateral y atelectasia adyacente. Corazón aumentado de tamaño. Aumento de calibre del tronco de la arteria pulmonar